Hallazgos:
Injerto valvular aórtico tricúspide, con moderada calcificación de sus velos (score 3/3), de movilidad limitada Los diámetros de la raíz aórtica son: Anillo: 21,2 x 29,8 mm. Área 4,98 mm². Perímetro del anillo: 8,40 cm. Porción sinusal mide 36,6 mm. Altura del anillo a la coronaria izquierda es de 15.7 mm y a la coronaria derecha 13.9 mm. En unión seno tubular mide 28,7 mm. Aorta ascendente tubular proximal alcanza 34,2mm. Aorta ascendente tubular distal alcanza 30,4 mm. Calcificación moderada a severa de la raíz aórtica y aorta ascendente proximal. Ángulo para mejor proyección de trabajo: Oblicua anterior izquierda 39°, craneal 26°. Arco aórtico de calibre normal, sin alteraciones parietales significativas. Origen conjunto de arteria lámina de carótida común izquierda, origen independiente de del arco aórtico de la vertebral izquierda. En el eje ilio femoral derecho el diámetro mínimo es de 8,3 mm mm a nivel de la ilíaca externa, sin áreas de estenosis focal, tortuosidad ni calcificación significativas. El diámetro mínimo en el eje ilio femoral izquierdo es de 8,2 mm en segmento ilíaco sin estenosis focales, calcificación ni tortuosidad significativa. El nacimiento de arterias coronarias es normal, con dominancia derecha. Corazón de tamaño normal. No se observan trombos intracavitarios. Injerto pulmonar de aproximadamente 27 mm, con mínima calcificación parietal, elementos valvulares engrosados. El tronco de la arteria pulmonar aumentado de calibre posterior al injerto, alcanzando un diámetro máximo de 39 mm. En el territorio vascular pulmonar no se observan evidentes defectos de llene que sugieran trombos. No se observan adenopatías hiliares o mediastínicas. Tráquea y bronquios permeables, de calibre normales. No se observan imágenes de condensación. Atelectasias subsegmentarias bilaterales, mayores a derecha y en bases pulmonares. Leve derrame pleural bilateral, mayor la izquierda. Estructura ósea sin lesiones destructivas o infiltrativas. Suturas metálicas de esternotomía línea media, continuas..

Impresión:
Dilatación post anastomosis del tronco de la arteria pulmonar, sugerente de hipertensión pulmonar. Accesos vasculares iliofemorales de amplitud suficiente. Derrame pleural bilateral mayor a derecha.